TC de tórax

Hallazgos:
Árbol traqueo-bronquial principal permeable. Opacidades en vidrio esmerilado periféricas en zonas posteriores de ambos pulmones, que pueden corresponder a fenómenos hipoventilatorios. No se observan imágenes de condensación. No se observa derrame pleural Corazón de tamaño normal. Grandes vasos mediastínicos de trayecto y calibre normales. Ateromatosis cálcica aórtica y de arterias coronarias. Adenopatías subcarinales de hasta 17 mm. Fracturas cabalgadas del cuarto y quinto arcos costales izquierdos. Se observa además fracturas no desplazadas en la porción anterior del octavo al décimo arcos costales izquierdos. Fracturas levemente desplazadas de las apófisis transversas izquierdas de L1 a L3.

Impresión diagnóstica:
Fracturas costales izquierdas. Fracturas de apófisis transversas izquierdas de L1 a L3. Ateromatosis cálcica aórtica y de arterias coronarias.